Tomografía computada de tórax

Hallazgos:
Adecuado contraste de la arteria pulmonar y sus ramas, no se observa defectos de llene en sugerentes de trombos. Tronco de la arteria pulmonar de calibre normal. Corazón de tamaño normal, con aumento de grosor de la pared del VI. No se observa derrame pericárdico. Calcificaciones en arterias coronarias. Aorta torácica de calibre normal, con placas de ateroma parcialmente calcificadas de superficie ulcerada en el arco y aorta descendente, también en el origen de los troncos supraaórticos, con compromiso mayor del 50% de la arteria subclavia izquierda. No se observaron adenopatías. Pequeña hernia hiatal por deslizamiento. No se observa derrame pleural. Vía aérea principal permeable, leve engrosamiento difuso de las paredes bronquiales e impactaciones mucosas de la vía aérea distal en los lóbulos inferiores. No se observa focos de condensación. Nódulo pulmonar calcificado en el lóbulo superior derecho, benigno. No se observa nódulos sospechosos. Tenue patrón de atenuación en mosaico pulmonar bilateral, con menor calibre estructuras vasculares en las áreas hipodensas, más acentuado en el lóbulo inferior izquierdo. Esqueleto torácico sin lesiones de carácter agresivo. Secuelas de fracturas costales anteriores derechas. Acuñamiento del cuerpo vertebral de T12.

Impresión:
Sin evidencias de tromboembolismo pulmonar. Leve hipertrofia ventricular izquierda. Algunos signos sugerentes de bronquiolitis constrictiva. Ateromatosis aortocoronaria, con placas de aspecto vulnerable aórticas y estenosis significativa próxima a la arteria subclavia izquierda. Acuñamiento vertebral dorsal inferior. Pequeña hernia hiatal.